Informe de TC de tórax

Hallazgos:
Árbol tráqueo-bronquial principal permeable. Grandes vasos mediastínicos de trayecto y calibre normales. Pulmones bien insuflados, sin focos de condensación ni nódulos. No se observa derrame pleural ni neumotórax. No se observa linfonodos mediastínicos aumentados de tamaño. Corazón de tamaño normal. En el hígado existe al menos 5 imágenes hipodensas, la mayor de ellas de 14 mm en el segmento II.

Impresión:
TC de tórax dentro de límites normales. Lesiones focales hepáticas, de naturaleza indeterminada en este examen, que de estimarse clínicamente necesario, se sugiere estudiar dirigidamente con ecotomografía.